TC de tórax
Descripción de hallazgos: La aorta torácica tiene un calibre de 34 mm segmento ascendente y 29 mm segmento descendente. La raíz aórtica muestra calcificación leve. La aorta ascendente no muestra calcificaciones, en especial en sitio de canulación. El arco aórtico muestra placas ateromatosas parcialmente calcificadas, al igual que la aorta descendente, con calcificación moderada. No se observa contacto directo entre la cara posterior del esternón y estructuras cardio vasculares mayores de mediastino. Calcificaciones parietales en arteria braquiocefálica derecha y subclavia izquierda. Árbol traqueo bronquial principal permeable. Pulmones adecuadamente insuflados, sin imágenes de condensación. Escasas imágenes de enfisema centrolobulillar y paraseptal de predominio en lóbulos inferiores. Superficies pleurales y pericardio sin alteraciones. Corazón de tamaño aumentado. Grandes vasos mediastínicos de trayecto y calibre normal. Calcificaciones de arterias coronarias. No se observan Linfonodos mediastínicos aumentado de tamaño. Espondilosis de columna dorsal. Tiroides aumentado de tamaño.
Impresión diagnóstica: Ateromatosis aortocoronaria. Enfisema pulmonar leve. Bocio.